Tomografía computada de tórax

Hallazgos:
Árbol traqueo-bronquial principal permeable. Pulmones sin imágenes de condensación. Pequeños nódulos de 3 mm en segmento anterior del lóbulo superior derecho (imagen 92), segmento lateral del lóbulo medio (imagen 171) y segmento apicoposterior del lóbulo superior izquierdo (imagen 100), sin cambios con estudio previo. No han aparecido nuevos nódulos. Opacidad subpleural mal definida de 8 mm de diámetro en el segmento basal posterior del lóbulo inferior izquierdo (imagen 273), similar a control previo. Superficies pleurales y pericardio sin alteraciones. Corazón de tamaño normal. Grandes vasos mediastínicos de trayecto y calibre normales. Reservorio de quimioterapia pectoral derecho con extremo distal en vena cava superior, sin cambios. No se observa linfonodos mediastínicos aumentados de tamaño. Cambios post quirúrgicos del cuerpo vertebral T11, tenue imagen osteoblástica en el aspecto anterior del cuerpo vertebral T7, inespecífica; ambas de similares características. No han aparecido nuevas lesiones óseas destructivas ni traumáticas.

Impresión:
Nódulos pulmonares bilaterales de naturaleza indeterminada, de similares características en comparación con estudio previo.